Informe de TC de tórax
Hallazgos: Masa sólida subcarinal lateralizada a izquierda de 55 x 53 x 68 mm en sus diámetros transverso, anteroposterior y longitudinal respectivamente. Esta lesión presenta centro hipodenso y realce heterogéneo y de predominio periférico, es de contornos irregulares y que determina estenosis del bronquio fuente izquierdo sin un claro plano de clivaje con su pared, comprime y margina parcialmente la aorta descendente, al igual que el esófago. Pequeña adenopatía hiliar derecha de 12 mm. No identifico otros linfonodos mediastínicos mayores de 10 mm. Tráquea y bronquio fuente derecho permeables. Pulmones hipoinsuflados, sin imágenes de condensación ni nódulos mayores de 5 mm. En relación a la língula inferior se observa engrosamiento septal predominantemente liso aunque en algunas zonas impresiona algo irregular. Enfisema pulmonar centroacinar leve. Bronquiectasias y bandas parenquimatosas retráctiles en el lóbulo superior izquierdo, de aspecto cicatricial. Atelectasia subsegmentaria del lóbulo inferior izquierdo. Superficies pleurales y pericardio sin alteraciones. Corazón de tamaño normal. Grandes vasos mediastínicos de trayecto y calibre normales. Calcificaciones en región sinusal aórtica. Esqueleto torácico sin lesiones óseas de aspecto agresivo.
Impresión: Masa sólida subcarinal izquierda, de aspecto neoplásico. Pudiera corresponder a un conglomerado de adenopatías de origen secundario. Engrosamiento septal irregular en língula, que puede ser por congestión linfática o linfangitis carcinomatosa. Enfisema pulmonar leve. Adenopatía hiliar derecha. Ateromatosis aórtica.